TOMOGRAFÍA COMPUTADA DE TÓRAX

HALLAZGOS:
La válvula aórtica presenta morfología tricúspide con extenso engrosamiento y calcificación de sus velos. La aorta ascendente no presenta placas ateromatosas de relevancia, sólo finas calcificaciones en su tercio distal. Troncos supraaórticos de origen convencional, con ateromatosis mixta en su origen, sin áreas de estenosis, ambas arterias subclavias son permeables, acentuadamente tortuosas. El arco aórtico distal y aorta descendente proximal presenta una placa ateromatosa gruesa (7 mm) de superficie marcadamente irregular, con múltiples ulceras, en su pared craneal. Aorta descendente tercio medio y tercio distal no presenta áreas de estenosis ni placas ulceradas. Aorta abdominal con acentuada calcificación de aspecto circunferencial especialmente segmento infrarrenal donde alcanza un diámetro de 9,5 mm. Ambas arterias iliacas calcificadas, tortuosas con áreas de estenosis en las ilíacas comunes (primitivas). Arterias femorales permeables. Diámetros aorta torácica: -Anillo valvular: 20 x 26 mm (con un perímetro de aproximadamente 40 mm). -Senos de Valsalva: 28 mm ; Altura senos de Valsalva: 14 mm. -Unión sino-tubular: 25 mm. -Diámetro máximo aorta ascendente: 31 mm. -Distancia anillo-coronaria izquierda: 11 mm -distancia anillo-coronaria derecha: 13 mm. -distancia aorta ascendente inmediatamente proximal al tronco braquiocefálico hasta plano válvula: 78 mm. -ángulo entre el eje mayor de la aorta ascendente y el plano valvular Ao: 83º Mejor proyección de trabajo estimada: oblicua anterior izquierda 12°, caudal 17°. Segmento abdominal e iliacas: -Diámetro mínimo aorta descendente: 9 mm. -Diámetro mínimo eje iliofemoral derecho: 6 mm (a nivel de la ilíaca primitiva). -Diámetro mínimo eje iliofemoral izquierdo: 4,5 mm (a nivel de ilíaca primitiva). Tráquea y bronquios principales permeables. En el segmento apical del lóbulo superior derecho se ve una imagen nodular de 11 mm de aspecto sospechoso. Atelectasia parcial del lóbulo inferior izquierdo. Leve derrame pericárdico. Derrame pleural bilateral mayor a izquierda. Corazón aumentado de tamaño. Calcificaciones del anillo valvular mitral. Hígado de forma y tamaño normal. Bazo aumentado de tamaño. Nefrectomía izquierda, riñón derecho presenta quistes simples. Asas intestinales de calibre y distribución normal. Vejiga distendida, de pared fina y contenido líquido homogéneo. Próstata aumentada difusamente de tamaño. Ganglios paratraqueales altos de hasta 8 mm.

IMPRESIÓN:
Extensa enfermedad ateromatosa de la aorta según lo descrito, con áreas de estenosis en el segmento ilíaco bilateral. Placa ulcerada del arco aórtico distal. Esclerosis valvular aórtica. Nódulo pulmonar de aspecto sospechoso en el lóbulo superior derecho. Adenopatías mediastínicas. Nefrectomizado izquierdo. Aumento de volumen prostático.